Descripción de hallazgos:
Examen técnicamente adecuado, con buena opacificación de la arteria pulmonar y sus ramas. No se observan defectos de llene en el árbol arterial pulmonar compatibles con trombos. Tronco de la arteria pulmonar de 27 mm de diámetro. Cámaras cardiacas de tamaño conservado, con relación VD/VI < 1. Grandes vasos mediastínicos sin alteraciones. No se observan linfonodos mediastínicos aumentados de tamaño. Superficies pleurales y pericardio sin alteraciones. Vía aérea principal permeable. No se observa focos de condensación ni nódulos pulmonares mayores de 6 mm. Esqueleto torácico sin lesiones de aspecto agresivo. Espondilosis dorsal multisegmentaria.

Impresión:
Examen sin evidencias de tromboembolismo pulmonar.